Hallazgos: Al comparar con examen previo ha disminuido la adenopatía pre-vascular visible. El resto de las adenopatías visualizadas en exámenes previos ya no se observan. En el parénquima pulmonar no han aparecido nódulos pulmonares. Hay una opacidad nodular en el lóbulo superior izquierdo que no presenta cambios en los controles. No se observan focos de condensación ni signos de compromiso intersticial. Corazón de tamaño normal.